TC de tórax
Hallazgos: Examen técnicamente adecuado, con buena opacificación de la arteria pulmonar y sus ramas. Se identifica un defecto de llene parcial compatible con un tromboembolismo pulmonar agudo que compromete una rama para los segmentos lingulares. Tronco de la arteria pulmonar de 28 mm de diámetro, con una relación Ap/Ao < 1. Cámaras cardiacas de tamaño conservado, con relación VD/VI < 1. Ateromatosis cálcica coronaria. Stent de revascularización ubicado en el tercio proximal de la circunfleja. Restantes vasos mediastínicos sin alteraciones. Mínima ateromatosis calcificada aórtica y de vasos supraaórticos. No se observa linfonodos mediastínicos aumentados de tamaño. Superficies pleurales y pericardio sin alteraciones. Árbol traqueo-bronquial principal permeable. Pulmones poco insuflados, sin imágenes de condensación ni nódulos sospechosos. Leve enfisema pulmonar bilateral mayormente centrolobulillar. Discretas bronquiectasias por tracción bibasales, mayor a derecha. Escasas opacidades lineales bilaterales, de aspecto atelectásico subsegmentario de predominio bibasal. Esqueleto torácico sin lesiones. En los segmentos abdominales visibles se identifican algunos divertículos de colon sin signos de complicación.
Impresión: Tromboembolismo pulmonar segmentario izquierdo de aspecto agudo que no determina sobrecarga ventricular. Leve enfisema pulmonar. Leves cambios fibróticos pulmonares bibasales. Ateromatosis calcificada aórtica, de vasos supraaórticos y coronarios. Divertículos de colon sin signos de complicación.